Informe de TC de tórax

Hallazgos:
Traquea y bronquios principales permeables. Nódulo pulmonar de 3 mm paracisural izquierdo en el lóbulo inferior izquierdo, sin cambios al comparar con examen anterior. Dado su pequeño tamaño no se realizó estudio con medio de contraste. La aorta ascendente mide 46 mm y la descendente 33 mm. El tronco de la arteria pulmonar mide 30 mm. Placas cálcicas en la pared aórtica y en arterias coronarias. Corazón de tamaño normal. No de observa derrame pleural. Linfonodos mediastínicos normales. Aplastamiento cuerpo vertebral dorsal bajo y lumbar.

Impresión:
Nódulo pulmonar posterior paracisural izquierdo sin cambios. Aterosclerosis aórtica y coronaria. Dilatación de la aorta ascendente sin cambios significativos. Aplastamiento de cuerpos vertebrales.